Tomografía computada de tórax

Hallazgos:
Árbol traqueo bronquial prijncipal permeable. Regular expansión de los campos pulmonares. Atelectasia de los segmentos apical y posterior del lóbulo superior derecho asociado a imágenes densas lineales de aspecto cicatricial. Numerosos nódulos pulmonares bilaterales difusamente distribuidas, de hasta 7 mm., muchos de ellos calcificados, Se identifica patrón de atenuación en mosaico bilateral difuso, posiblemente reflejando patología de la vía aérea pequeña. Linfonodos mediastínicos menores de 10 mm en ubicaciones petraqueal, carinal. La silueta cardíaca de tamaño conservado, sin derrame pericárdico. Calcificaciones de las arterias coronarias. Aorta torácica y grandes vasos de trayecto conservado. Calcificaciones parietales de la aorta torácica y origen de los troncos supraaórticos. Calcificaciones en arterias coronarias. Nódulo sólido-quístico tiroideo derecho de 20 x 11 mm.

Impresión:
Nodulos pulmonares bilaterales, algunos de aspecto benigno (calcificados) y otros de naturaleza indeterminada, posiblemente metástasis. Atelectasia cicatricial de los segmentos apical y posterior del lóbulo superior derecho. Ateromatosis cálcica aórtica y coronaria.